Tomografía computada de tórax
Hallazgos: Se ha retirado el tubo traqueal. Árbol traqueo-bronquial principal permeable, con algunas secreciones en el bronquio fuente derecho. Persisten las bronquiectasias quísticas y cilíndricas en el segmento anterior del lóbulo superior izquierdo y en língula, sin cambios. Atelectasia casi completa del lóbulo inferior derecho y parcial del lóbulo inferior izquierdo. No han aparecido focos de condensación. Se ha instalado una endoprótesis metálica esofágica que abarca desde el tercio distal del esófago, a la altura de la carina, hasta el fondo gástrico. A través de esta, ingresa un sonda enteral con extremo infradiafragmático. Leve cantidad de líquido y aumento difuso densidad tejido adiposo periesofágico inferior, asociado a dos pequeñas colecciones líquidas, una de ellas ubicadas por detrás de la vena cava inferior, con algunas burbujas de gas, que mide aproximadamente 31 x 13 mm y que no es posible descartar que esté comunicada con el espacio pleural; otra en el mediastino posterior e inferior retroesofágica de aproximadamente 29 x 19 mm, no evidentes en examen previo. Catéter venoso yugular derecho con extremo distal en vena cava superior, sin cambios en su posición. Dos tubos de drenaje pleural, el derecho en el aspecto posterior del tercio medio del espacio pleural y el izquierdo en situación mediastínica anterior, sin cambios en su posición. Otros dos drenajes que ingresa por vía abdominal, con extremos distales en la región paraesofágica izquierda y en el espacio pleural derecho inferior. Neumotórax bilateral laminar de similar magnitud. Persiste derrame pleural bilateral moderado, mayor que en examen previo, con algunos lóculos en el lóbulo superior y leve realce de las hojas pleurales a derecha. Algunas burbujas en el espesor del derrame en el aspecto posteromedial a derecha, presentes en examen previo. Corazón de tamaño conservado. No se observa derrame pericárdico. Calcificaciones en arterias coronarias. Grandes vasos mediastínicos de calibre conservado, con algunas placas de ateroma parcialmente calcificadas en la aorta. Persisten linfonodos mediastínicos subcarinales aumentados de tamaño. Mínimo neumomediastino, de menor cuantía. Se mantiene el enfisema de las partes blandas de la pared torácica, en región cervical y axilar bilaterales, de menor cuantía respecto a estudio previo.
Impresión: Endoprótesis esofágica bien situada. Cambios inflamatorios periesofágicos inferiores, con dos pequeñas colecciones en mediastino posterior, según lo descrito. Moderado derrame pleural bilateral, de mayor cuantía, complicado a derecha. Neumotórax laminar bilateral y mínimo neumomediastino.